Tomografía computada de tórax
Hallazgos: Insuflación pulmonar adecuada. Arbol tráqueo bronquial principal permeable. Estructuras vasculares mediastínicas sin alteraciones. No se observa linfonodos mediastínicos aumentados de tamaño. Escasas placas calcificadas en las paredes aórticas. Cámaras cardíacas de tamaño normal. No se observa derrame pleural. No se observa derrame pericárdico.
Impresión: Examen sin hallazgos patológicos significativos.